Tomografía computada de tórax
Hallazgos: Árbol traqueo-bronquial principal permeable. Secreciones en el bronquio hacia el lóbulo inferior izquierdo. Pulmones hipoinsuflados. Compromiso intersticial bibasal caracterizado por presencia de panal y bronquiectasias. Atelectasia y condensación basal izquierda. Vidrio esmerilado difuso en segmento lingular superior e inferior. Aumento de densidad en la base del pulmón derecho sobre panal previo. Enfisema paraseptal y centrolobulillar bilateral. Superficies pleurales y pericardio sin alteraciones. Corazón aumentado de tamaño. Calcificación de coronarias y anillo valvular aórtico. Importante elongación de la aorta, con multiples placas parietales calcificadas. Tronco de la pulmonar dilatada, mide 36mm de diámetro. No se observan linfonodos mediastínicos aumentados de tamaño. Fractura conminuta del sexto arco costal posterior, con fragmentos óseos sin masa de partes blandas, con densidad ósea muy disminuida. Fractura antigua consolidada de primer arco costal izquierdo. Fractura con callo óseo en el quinto arco costal anterior derecho. Fractura discretamente desplazada de la escápula izquierda, que compromete la fosa subescapular. Sonda nasogástrica con extremo distal intragástrico. Alambres de esternotomía continuos. Incidentalmente, quistes renales bilaterales y nódulo suprarrenal izquierdo de 9mm, con densidad grasa, compatible con mielolipoma.
Impresión diagnóstica: Bronquio hacia el lóbulo inferior izquierdo con secreciones, asociado a atelectasia y condensación basal izquierda, compatible con diagnóstico de referencia. Compromiso intersticial bibasal compatible con fibrosis, patrón de posible UIP. El aumento de densidad sobre el panal de la base derecha sugiere condensación sobreagregada. Enfisema paraseptal y centrolobulillar bilateral. Signos de hipertensión pulmonar. Fracturas costales bilaterales y de la escápula izquierda. Mielolipoma suprarrenal izquierdo.